Informe de TC de tórax

Hallazgos:
Tráquea y bronquios fuentes permeables. Disminución de volumen de lóbulo superior izquierdo, con algunas bronquiectasias y fenómenos de retracción. Enfisema pulmonar centrolobulillar bilateral. Atelectasia parcial de los lóbulos inferiores. Algunos nódulos pulmonares bilaterales de hasta 3 mm. Moderado derrame pleural bilateral. No se observa neumotórax. Grandes vasos mediastínicos permeables y de calibre conservado, con algunas placas de ateroma parietales aórticas. Corazón de tamaño conservado. Linfonodos mediastínicos de tamaño conservado. Linfonodo supraclavicular izquierdo de 12 mm. Linfonodos periesofágicos Engrosamiento parietal neoplásico del tercio medio y distal del esófago, con endoprótesis en su lumen, con una solución de continuidad de aproximadamente 8 mm en su aspecto lateral izquierdo, a nivel de la vena pulmonar inferior, asociado a una colección líquida con burbujas de gas en el mediastino adyacente, de paredes parcialmente definibles, que mide aproximadamente 22 x 21 x 74 mm. Leve cantidad de líquido y gas periesofágico. Líquido laminar perigástrico. Dilatación leve de la vía biliar intra y extrahepática. Menor realce del parénquima del riñón derecho respecto al contralateral. Imagen nodular esclerótica de 8 mm en el aspecto anterior izquierdo del cuerpo vertebral T3, inespecífica. Signos de mastectomía derecha.

Impresión:
Engrosamiento parietal esofágico neoplásico, con prótesis endoluminal, con signos de perforación asociado a colección mediastínica. Moderado derrame pleural bilateral y atelectasia parcial de los lóbulos inferiores. Enfisema pulmonar. Cambios de aspecto postactínico en el lóbulo superior izquierdo. Leve dilatación de la vía biliar intra y extrahepática. Menor realce del riñón derecho.